Descripción de hallazgos:
Árbol traqueobronquial principal permeable. Discreto ascenso del hemidiafragma izquierdo. No se observan imágenes de condensación. Nódulos pulmonares ubicados en lóbulo medio y lóbulos inferiores de hasta 4 mm, sin cambios significativos con respecto a examen previo. No se observa derrame pleural ni neumotórax. Grandes vasos mediastínicos de calibre normal. Escasas placas de ateroma parietales aórticas hipodensas. Corazón de tamaño normal. No se observa derrame pericárdico. Linfonodos mediastínicos de tamaño normal.

Impresión:
Pequeños nódulos pulmonares bilaterales estables con respecto a examen previo.